TC de tórax
Descripción de hallazgos: Flap de disección que compromete la aorta desde la unión sinotubular en la raíz aórtica hasta las arterias ilíacas, extendiéndose a los segmentos proximales de las arterias femorales. Los troncos supraaórticos se originan del lumen verdadero y el flap de disección se extiende a través de la AC común derecha. El tronco celíaco, las arterias renales, arteria mesentérica superior y arteria mesentérica inferior nacen del lumen verdadero. No se observa compromiso de la raíz aórtica. El diámetro máximo de la aorta ascendente es de 33 mm y de la aorta descendente de 30 mm. Tronco arteria pulmonar permeable y de calibre normal. Corazón de tamaño normal. Leve derrame pericárdico. Leve derrame pleural bilateral. Catéter superior del ECMO en el origen de AC común derecha y catéter inferior en la aurícula derecha. No se observa líquido libre peritoneal. Bazo heterogéneo, con múltiples imágenes hipodensas de aspecto isquémico. Resto del estudio sin variaciones significativas respecto a tomografía reciente.